Informe de TC de tórax
Hallazgos: Vía aérea principal permeable. Algunas bronquiectasias cilíndricas en el segmento posterior del lóbulo superior derecho y discretas bandas retráctiles del parénquima adyacente. No se observa focos de condensación ni nódulos pulmonares sospechosos. No se observa derrame pleural. Superficie pleural lisa. Acentuada dilatación de la aorta ascendente, mide aproximadamente 56 mm. Restantes vasos mediastínicos de calibre normal. Calcificaciones escasas en la aorta descendente y en el plano valvular aórtico. Corazón de tamaño conservado. Calcificaciones en arterias coronarias. No se observa derrame pericárdico. Linfonodos mediastínicos de tamaño normal. Esqueleto torácico sin lesiones destructivas Disminución difusa de la densidad hepática.
Impresión: Bronquiectasias del lóbulo superior derecho. Dilatación severa de aorta ascendente. Ateromatosis aortocoronaria. Esteatosis hepática difusa.